DESCRIPCIÓN DE HALLAZGOS: No hay calcificación de la aorta ascendente. La tabla interna del esternón contacta directamente a la aurícula derecha en su tercio más caudal.Tráquea y bronquios principales permeables. No se observa imágenes de condensación. Pequeño nódulo subpleural sólido basal derecho de 5 mm (imagen 102), con características de linfonodo. Finas bandas atelectásicas bibasales. Superficies pleurales y pericardio sin alteraciones. Corazón de tamaño aumentado a expensas de crecimiento severo auricular izquierdo, moderada dilatación de la aurícula derecha. Calcificaciones de los velos valvulares mitrales, sin calcificación significativa del anillo. Grandes vasos mediastínicos de calibre y trayecto conservados. Leve ateromatosis calcificada aórtica y supra aórtica. No se identifican linfonodos mediastínicos mayores a 10 mm. No se observan lesiones óseas infiltrativas ni destructivas.
IMPRESIÓN DIAGNÓSTICA: Cardiomegalia a expensas de crecimiento biauricular de predominio izquierdo. Leve ateromatosis calcificada aórtica y supra aórtica.